TC de tórax

Descripción de hallazgos:
En el territorio vascular pulmonar no se observan defectos de llene que sugieran tromboembolismo. El tronco de la arteria pulmonar es normal y la relación ventrículo derecho-ventrículo izquierdo es menor de 1. Llama la atención dilatación de la aurícula y el ventrículo derecho. Linfonodos mediastínicos de tamaño normal. En el parénquima no se observan focos de condensación ni signos de enfermedad intersticial. En el lóbulo medio se observa un pequeño nódulo de 4 mm. de diámetro, no calcificado. Opacidades hipoventilatorias basales bilaterales. No se observa derrame pleural.

Impresión diagnóstica:
Examen negativo para tromboembolismo pulmonar. Corazón aumentado de tamaño a expensas de cavidades derechas. Pequeño nódulo pulmonar en el lóbulo medio posiblemente un hallazgo benigno.